Hallazgos: Árbol tráqueo-bronquial principal permeable. Algunas secreciones en relación al bronquio fuente derecho. Aumento difuso del grosor de las paredes bronquiales en forma bilateral. Persisten signos de disminución de volumen del pulmón izquierdo, predominantemente en el lóbulo superior, asociado a discreta dilatación bronquial. No se observa focos de condensación. Dos nódulos pulmonares sólidos en el segmento lateral del lóbulo medio, de aproximadamente 4 mm (imágenes 145 y 175), sin cambios significativos. Imágenes lineales irregulares en el segmento lateral del lóbulo medio, con aspecto de cambios fibrocicatriciales, sin cambios. Imágenes de aspecto enfisematoso paraseptal aisladas en el lóbulo superior izquierdo. Corazón de tamaño normal. No se observa derrame pleural. Pericardio sin alteraciones. Grandes vasos mediastínicos de calibre y trayecto normales. No se observa linfonodos mediastínicos aumentados de tamaño. Fractura del séptimo arco costal derecho, de aspecto antiguo. Resto de esqueleto torácico sin lesiones óseas traumáticas ni infiltrativas evidentes.
Impresión diagnóstica: Cambios cicatriciales en el lóbulo superior izquierdo y lóbulo medio. Signos de enfermedad de la vía aérea, sin variaciones significativas. Nódulos pulmonares estables.